Hallazgos: Árbol tráqueo-bronquial principal permeable. Grandes vasos mediastínicos de trayecto y calibre normal. Pulmones bien insuflados, sin sombras de condensación ni nódulos. No se observa derrame pleural. No se observa linfonodos mediastínicos aumentados de tamaño. Corazón de tamaño normal.
Impresión: Examen sin hallazgos patológicos. /addendum 6/16/2010 Addendum escrito por: Addendum: A petición del médico tratante se agrega al informe la presencia de una lesión expansiva de estirpe adiposa entre los planos musculares del hombro derecho, rodeando parcialmente el húmero proximal. En el espesor de esta se observa algunas densidades lineales. No es posible precisar las dimensiones de esta lesión dado que parte de ella queda fuera de los límites de esta exploración.